HALLAZGOS: Válvula aórtica tricúspide, con engrosamiento de sus velos y mínima calcificación, de movilidad normal, prolapso del velo derecho. Escasas placas ateromatosas calcificadas parietales en aorta ascendente y arco aórtico. Troncos supraaórticos permeables y de calibre conservado. Los diámetros de la raíz aórtica son: Anillo: 27.1 x 24.1 mm. Área: 515 mm². Perímetro del anillo: 82 mm. Porción sinusal : ancho 32mm , altura 22mm. Altura del anillo a la coronaria izquierda:16 mm Altura del anillo a la coronaria derecha: 13 mm. Unión sinotubular: 28 x 28 mm. Aorta ascendente: 31 x 32 mm. Extremidad inferior derecha: En el eje ilio femoral derecho el diámetro mínimo es de 6,8 mm a nivel de la ilíaca externa, con escasas calcificaciones parietales, sin áreas de estenosis focal. Leve tortuosidad en segmento ilíaco. Extremidad inferior izquierda: El diámetro mínimo en el eje ilio femoral izquierdo es de 7,5 mm en segmento ilíaco externo, con mínimas calcificaciones, sin estenosis focales significativas. Moderada tortuosidad en el segmento ilíaco. Aorta abdominal Escasas placas calcificadas marginales de la aorta abdominal. No se identifican placas vulnerables, aneurismas, flaps de disección ni segmentos estenóticos. Vasos coronarios El nacimiento de arterias coronarias es normal, con dominancia izquierda. Ateromatosis cálcica de arterias coronarias, predominantemente en la arteria descendente anterior y sus ramas diagonales, no se aprecia estenosis significativas en los segmentos proximales. Corazón de tamaño aumentado, dilatación de aurícula izquierda hasta 37 cm² con orejuela permeable. No se observan trombos intracavitarios. El tronco de la arteria pulmonar mide 22 mm. En el territorio vascular pulmonar no se observan evidentes defectos de llene que sugieran trombos. No se observan adenopatías hiliares o mediastínicas. Árbol traqueobronquial principal permeable. No se observan imágenes de condensación. Pequeño nódulo pulmonar de 4 mm en el segmento lateral del lóbulo medio, sin cambios. Tenues áreas de vidrio esmerilado de predominio basal y subpleural bilateral asociado a leve engrosamiento parietal bronquiolar, que puede estar en contexto de enfermedad de la vía aérea pequeña. Leve enfisema paraseptal. Superficie pleural y pericardio sin alteraciones. Fractura conminuta por aplastamiento del cuerpo vertebral de T12, con acuñamiento anterior y con leve retropulsión de un fragmento óseo de aproximadamente 4 mm. Hígado de tamaño disminuido, con prominencia del lóbulo caudado, de contorno nodular. Quistes renales bilaterales. Shunts esplenorrenales. Leve esplenomegalia. Persiste la lesión poliploide del antro gástrico, adenopatías adyacentes al antro y en el ligamento gastrohepático. Mínima cantidad de líquido peritoneal. Divertículos colónicos, sin signos de complicación. Hernia inguinal indirecta izquierda, sin signos de complicación.
IMPRESIÓN DIAGNÓSTICA: Leve ateromatosis aortoilíaca, accesos vasculares iliofemorales de amplitud suficiente, sin calcificaciones significativas ni estenosis focales. Ateromatosis de arterias coronarias. Nódulo pulmonar derecho estable. Leve enfisema paraseptal. Fractura por aplastamiento de T12. Daño hepático crónico con signos de hipertensión portal. Lesión polipoidea del antro gástrico. Quistes renales bilaterales. Divertículos de colon sin signos de complicación.